Tomografía computada de tórax

Descripción de hallazgos:
Vía aérea principal permeable. No se observa focos de condensación ni nódulos pulmonares de carácter sospechoso. El vidrio esmerilado difuso bilateral ha disminuido significativamente, persistiendo sólo en los lóbulos inferiores y en menor magnitud que en examen previo. Trazas de enfisema centroacinar. Superficie pleural lisa, sin derrame. Grandes vasos mediastínicos de calibre conservado. Corazón de tamaño normal. No se observa derrame pericárdico. Linfonodos hiliares y mediastínicos normales. Esqueleto torácico sin lesiones de aspecto agresivo. Aerobilia.

Impresión:
Significativa disminución del vidrio esmerilado bilateral.